TC de tórax
Antecedentes clínicos: Hematuria estudio.
Hallazgos: Tráquea y bronquios permeables, de calibre conservado. Leve engrosamiento bronquial bilateral. Parénquima pulmonar sin focos de condensación ni nódulos sospechosos. Quiste enfisematoso aislado en el lóbulo inferior izquierdo. No se observa derrame pleural. Aorta torácica y arteria pulmonar de calibre conservado. Placas de ateroma en la pared aórtica. Corazón de tamaño normal. No se observan adenopatías hiliares o mediastínicas. Linfonodos cervicales inferiores y axilares normales. Estructura ósea sin lesiones destructivas o infiltrativas.
Impresión: Examen sin hallazgos significativos.